Informe de TC de tórax
Hallazgos: Árbol tráqueo-bronquial principal permeable. No se observan imágenes de condensación ni nódulos sospechosos mayores a 4 mm. Imagen quística de 7 mm en el segmento basal posterior derecho, inespecífica. Superficies pleurales y pericardio sin alteraciones. Corazón de tamaño normal. Grandes vasos mediastínicos de trayecto y calibre conservado. No se observan linfonodos. Esqueleto torácico sin lesiones destructivas.
Impresión diagnóstica: Examen sin evidencia de diseminación torácica de primario conocido.